TC de tórax

Descripción de hallazgos:
El nódulo de 6 mm. de segmento superior del lóbulo inferior izquierdo ha disminuido de tamaño, mide 3.5 mm. (medía 6 mm.). Ha disminuido en engrosamiento septal y el compromiso en vidrio esmerilado en ambos pulmones, especialmente en el lado izquierdo. Disminución del derrame pleural. Disminución de tamaño de las adenopatías hiliares derechas. Compromiso mediastínico sin variación. Disminución de tamaño de los nódulos cutáneos izquierdos. El de mayor tamaño que medía 17 mm actualmente mide 10 mm. Disminución de tamaño de adenopatías axilares izquierdas